Descripción de hallazgos:
Examen técnicamente adecuado, con buena opacificación de la arteria pulmonar y sus ramas. No se observan defectos de llene en el árbol arterial pulmonar compatibles con trombos. Tronco de la arteria pulmonar de 27 mm de diámetro. Ventrículo derecho de mayor tamaño, con relación VD/VI > 1, asociado a rectificación del tabique interventricular. No se aprecia derrame pericárdico. Grandes vasos mediastínicos sin alteraciones. Catéter venoso yugular derecho con extremo distal en vena cava superior. No se observan linfonodos mediastínicos aumentado de tamaño. Leve derrame pleural bilateral. Árbol traqueo-bronquial principal permeable. No se observan imágenes de condensación. Atelectasias subsegmentarias en ambos lóbulos inferiores. Nódulo en vidrio esmerilado de 3 mm en el segmento apicoposterior (imagen 55). Discreto engrosamiento septal liso bilateral, que puede estar en contexto congestivo. Esqueleto torácico sin lesiones traumáticas ni infiltrativas.

Impresión:
Examen sin evidencias de tromboembolismo pulmonar. Dilatación de cámaras cardíacas derechas. Signos de congestión pulmonar. Derrame pleural bilateral leve. Atelectasias subsegmentarias bibasales. Nódulo pulmonar izquierdo, inespecífico.